Informe de TC de tórax
Descripción de hallazgos: Vía aérea principal permeable. Tubo endotraqueal con extremo a 6.3 de la carina. Pulmones poco insuflados. Focos de condensación atelectásicos en lóbulos inferiores. Moderado derrame pleural bilateral. No se observa neumotórax. Grandes vasos mediastínicos de trayecto y calibre normales, con algunas placas de ateroma parietales aórticas. Corazón de tamaño conservado, con placa de ateromas calcificadas en arterias coronarias. Catéter venoso yugular derecho con extremo en vena cava superior No se observa linfonodos mediastínicos mayores de 10 mm. Esofagostomía y cambios postquirúrgicos de interposición enteral en mediastino anterior. Suturas metálicas en piel a nivel de la línea media anterior.
Impresión: Focos de condensación atelectásicos bibasales asociados a moderado derrame pleural bilateral. Ateromatosis cálcica aórtica y de arterias coronarias.